TC de tórax

Hallazgos:
Árbol traqueobronquial principal permeable. Pulmones adecuadamente insuflados, sin imágenes de condensación. Nódulo sólido de 5 mm, en el ápice derecho y dos linfonodos en cisura menor, sin cambios. Superficies pleurales y pericardio sin alteraciones. Corazón de tamaño normal. Grandes vasos mediastínicos de trayecto y calibre normales. La arteria pulmonar mide 29 mm. Linfonodos hiliares o mediastínicos de tamaño normal. Esqueleto torácico sin lesiones.

Impresión diagnóstica:
Sin evidencias de enfermedad neoplásica en el tórax.